Informe de TC de tórax
Antecedentes clínicos: Obs tromboembolismo pulmonar.
Descripción de hallazgos: Artefactos de movimiento que limitan parcialmente la evaluación. En el territorio vascular pulmonar no se observan defectos de llene que sugieran trombos. El tronco de la arteria pulmonar de calibre conservado, mide 20 mm. Corazón de tamaño normal con una relación VD - VI menor de 1. No se observan trombos intracavitarios. Aorta torácica de trayecto y calibre conservado. Placas de ateroma en la pared aórtica. No se identifican adenopatías hiliares o mediastínicas. Tráquea con secreciones en el lumen. Secreciones endobronquiales que se extienden al bronquio para el lóbulo superior e inferior izquierdo. También se observan algunas secreciones endobronquiales en segmentos basales del lóbulo inferior derecho. Atelectasia obstructiva de gran parte el lóbulo inferior izquierdo con broncograma mucoso en su espesor. Numerosos opacidades nodulares centrolobulillares con morfología de árbol en brote en el lóbulo superior e inferior izquierdo. Escasas micronódulos en el lado derecho. No se observa derrame pleural. Estructura ósea sin lesiones destructivas o infiltrativas.
Impresión: Examen sin hallazgos sugerentes tromboembolismo pulmonar. Secreciones endobronquiales principalmente en el árbol bronquial izquierdo. Atelectasia obstructiva y condensación de los segmentos basales del lóbulo inferior izquierdo. Signos de bronquiolitis infecciosa izquierda.